TC DE TÓRAX

ANTECEDENTES CLÍNICOS:
Neumonía. Obs tromboembolismo pulmonar.

DESCRIPCIÓN DE HALLAZGOS:
En el territorio vascular pulmonar no se observan defectos de llene que sugieran trombos. El tronco de la arteria pulmonar de calibre normal, mide 28 mm. Corazón de tamaño normal, sin trombos intracavitarios. No se observan signos de sobrecarga derecha. Aorta de trayecto y calibre conservado. Ha aumentado la extensión de las opacidades pulmonares, especialmente en la mitad superior y el tercio medio de ambos pulmones con predominio de condensación. Compromete entre un 30 - 40% del parénquima. No se observa derrame pleural. Linfonodos mediastínicos levemente aumentados de tamaño. Esófago de grosor conservado. Estructura ósea sin lesiones.

IMPRESIÓN:
Examen sin evidencia de tromboembolismo pulmonar. Aumento del compromiso pulmonar bilateral con predominio de condensación en este control.